Hallazgos:
Tráquea y bronquios principales permeables. En el parénquima pulmonar no se observan focos de condensación ni signos de enfermedad intersticlal. No se identifican nódulos pulmonares. En el mediastino los grandes vasos tienen configuración conservada. El tronco de la arteria pulmonar aumentado de tamaño, mide 3.1 cm.. Corazón de tamaño normal. Engrosamiento pericárdico en la región anterior. Linfonodos mediastínicos de tamaño normal.

Impresión:
Engrosamiento pericárdico. Arteria pulmonar aumentada de calibre.